Descripción de hallazgos: Tráquea y bronquio fuentes principales permeables. Aorta elongada. Calcificaciones parietales de la aorta a nivel del arco y aorta descendente. La arteria pulmonar mide 32 mm. Enfisema centrolobulillar, mayor en los lóbulos superiores.. Pequeños nódulos pulmonares bilaterales de 3 mm o menos. Pequeño derrame pleural derecho asociado a fenómenos atelectásicos basales. No se observa neumotórax. No se observa linfonodos aumentados de tamaño. Corazón de tamaño normal. En ventana ósea no observo lesiones.
Impresión diagnóstica: Enfisema centrolobulillar. Pequeños nódulos pulmonares de naturaleza indeterminada. Derrame pleural derecho leve. Aumento de calibre del tronco de la arteria pulmonar.